TC DE TÓRAX

ANTECEDENTE CLINICO: Sarcoma de alto grado. Etapificación. Árbol traqueo bronquial principal permeable. No se observa linfonodos mediastínicos aumentados de tamaño. Grandes vasos mediastínicos sin alteraciones. Cámaras cardiacas de tamaño normal. Imágenes aisladas de enfisema centrolobulillar. Nódulo periférico de 2 mm de diámetro en el segmento basal lateral del lóbulo inferior derecho. Dos nódulos de 3 mm de diámetro periférico en el segmento superior del lóbulo inferior izquierdo.

IMPRESIÓN DIAGNÓSTICA:
Pequeños nódulos pulmonares de naturaleza indetermina.